Hallazgos:
Árbol traqueobronquial permeable con escasas secreciones adheridas a la pared traqueal. No se observan focos de condensación ni nódulos pulmonares mayores de 3 mm. Mínimo enfisema paraseptal. Superficies pleurales y pericárdico sin alteraciones. Grandes vasos mediastínicos de calibre conservado. Corazón de tamaño normal. No se observan linfonodos mediastínicos de tamaño aumentado. Esqueleto torácico sin lesiones destructivas evidentes. Espondilosis dorsal. Se ha retirado reservorio de quimioterapia.

Impresión diagnóstica:
Estudio torácico sin evidencia de diseminación de primario conocido. Resto del examen sin variaciones significativas.